Descripción de hallazgos:
Examen técnicamente adecuado, con adecuada opacificación de la arteria pulmonar y de sus ramas principales. No se identifican defectos de llene sugerentes de tromboembolismo pulmonar. Cámaras cardíacas de tamaño normal, con adecuada relación del VD / VI. Tronco de la arteria pulmonar de calibre normal, mide 27 mm. Pericardio fino, sin derrame. No se observa derrame pleural significativo ni engrosamientos nodulares pleurales. Restantes grandes vasos mediastínicos de calibre y trayecto habitual. No se identifican adenopatías en el mediastino. Vía aérea central principal permeable. No se observan imágenes de condensación ni nódulos sospechosos. Bandas parenquimatosas de aspecto atelectásico en ambas bases pulmonares, algo mayores a derecha. Esqueleto torácico sin lesiones destructivas evidentes.

Impresión:
Examen sin evidencia tromboembolismo pulmonar.